DESCRIPCIÓN DE HALLAZGOS: Tráquea y bronquios principales permeables. En el parénquima pulmonar se advierte focos de aumento de la densidad en “vidrio esmerilado, comprometiendo la región anterior del lóbulo medio, segmento anterior del lóbulo superior izquierdo. Que han aumentado respecto a control previo. Atelectasia pasiva de la porción dependiente de ambos lóbulos inferiores. No observo nódulos pulmonares. La aorta torácica de calibre normal. Respecto a la arteria pulmonar actualmente presenta un catéter en su interior, el cual tiene un loop a nivel del ventrículo derecho. El tronco de la arteria pulmonar mide 3.2 cm. Persisten las múltiples imágenes de tromboembolismo bilateral y se ha agregado una imagen de trombo cabalgado en el tronco de la arteria pulmonar, extendiéndose hacia ambas ramas principales ocupando parcialmente su lumen, no evidente en el estudio previo. No observo derrame pleural. Corazón con importante aumento de tamaño del ventrículo derecho, lo que no ha variado respecto a examen previo. Se ha agregado un derrame pericádico laminar. Esófago torácico con sonda en su interior, demás características normales.
IMPRESIÓN DIAGNÓSTICA: Pequeños focos de aumento de la densidad en “vidrio esmerilado” en ubicaciones descritas, pudieran ser de origen infeccioso. Tromboembolismo pulmonar bilateral, con evidencia de un nuevo trombo respecto al control previo. Signos de sobrecarga del ventrículo derecho e hipertensión pulmonar, sin variación respecto a control previo.